TC DE TÓRAX
HALLAZGOS: Catéter de quimioterapia con extremo en vena cava superior. Alrededor del trayecto del catéter en la vena cava se observa un defecto de llene compatible con trombo. Distal a este punto la vena cava superior se visualiza disminuida significativamente de calibre. Tronco braquiocefálico izquierdo permeable. La vena subclavia derecha se observa parcialmente contrastada. Grandes vasos arteriales de trayecto y calibre conservado. Arterio-esclerosis aórtica. Corazón de tamaño normal. Linfonodos mediastínicos de tamaño normal. Tráquea y bronquios permeables. Opacidades de aspecto hipoventilatorio basal posterior bilateral. No se observa derrame pleural. Hernia hiatal por deslizamiento.
IMPRESIÓN DIAGNÓSTICA: Trombosis pericatéter. Estenosis de vena cava superior distal. Arterio-esclerosis aórtica. Hernia hiatal.